DESCRIPCIÓN DE HALLAZGOS:
Enfisema y cambios cicatriciales sin variaciones. Nódulos pulmonares bilaterales sin variaciones al comparar con estudio anterior de enero. No se observan focos de condensación. Superficies pleurales normales. Corazón y grandes vasos mediastínicos sin variaciones. Arterio-esclerosis aórtica. No se observan lesiones óseas destructivas.